Informe de TC de tórax
Hallazgos: Árbol tráqueo bronquial principal permeable. No se observan imágenes de condensación, derrame pleural o neumotórax. No se observan nódulos pulmonares sospechosos. Superficies pleurales lisas. Grandes vasos mediastínicos de calibre y trayecto normal. La aorta ascendente mide 28 mm y el tronco de la arteria pulmonar mide 25 mm. No se observa linfonodos mediastínicos aumentados de tamaño. No se observan lesiones óseas en el esqueleto torácico. Tiroides aumentada de tamaño.
Impresión: Bocio.